Hallazgos: Artefacto de movimiento que limita parcialmente la evaluación. Tráquea y bronquios principales permeables. Engrosamiento bronquial bilateral, mayor en relación a los sitios de condensación y focos de relleno alveolar. Foco de condensación periférico con imagen aérea adyacente, localizado en el aspecto antero lateral del ápice pulmonar derecho, que pudiera corresponder a foco cavitado o condensación adyacente a las bullas enfisematosas. Numerosas opacidades centrolobulillares en vidrio esmerilado y focos de relleno alveolar de distribución peribronquial, más evidentes en segmento posterior de lóbulo superior derecho y en lóbulo inferior derecho, siendo algo menores escasos en el lóbulo inferior izquierdo. Moderado a severo enfisema paraseptal, quistes subpleurales y enfisema centroacinar bilateral, de predominio en lóbulos superiores. Nódulo pericisural derecho de 8 mm. Moderado derrame pleural derecho con densidad líquida y leve derrame izquierdo, que asocian algunas opacidades atelectásicas adyacentes. Leve derrame pericárdico, con un espesor de hasta 8 mm. Aorta torácica de calibre normal, con algunas placas ateromatosas hipodensas en el arco. Tronco de la arteria pulmonar de 29 mm. Numerosas adenopatías paratraqueales superiores e inferiores derechas, hiliares bilaterales, paraaórticas y subcarinales, las de mayor tamaño hiliares y subcarinales de hasta 21 mm. También se aprecian pequeñas adenopatías en ambas cadenas mamarias internas de hasta 7 mm. Linfonodos paracardíacos derechos de hasta 6 mm. Algunos linfonodos axilares bilaterales prominentes, miden hasta 17 mm en su eje longitudinal mayor, aunque conservan un hilio graso habitual. Esqueleto torácico sin lesiones agresivas evidentes.
Impresión: Foco de condensación apical derecho y múltiples opacidades peribronquiales bilaterales, de aspecto infeccioso-inflamatorio. Se sugiere controlar el foco de condensación apical derecho dado sus características. Moderado a severo enfisema pulmonar. Derrame pleural derecho moderado y leve izquierdo. Leve derrame pericárdico. Múltiples adenopatías mediastínicas, en cadenas mamarias internas y axilares bilaterales, de naturaleza indeterminada. Pudieran estar en el contexto de un síndrome linfoproliferativo. Ateromatosis aórtica.